TC de tórax
Hallazgos: Cateter de quimioterapia con su extremo distal en vena cava superior. Tráquea y bronquios principales de calibre conservado y permeable. Arco aórtico, tronco de la arteria pulmonar y vaso supra aórtico de calibre conservado. Corazón de tamaño normal. No se observa derrame pericárdico. No se observa adenopatías mediastínicas. Parénquima pulmonar de adecuada transparencia. Nódulo de 3 mm en el segmento apicoposterior del LSI, no visible en examen anterior. No se observa foco de condensación. No se observa derrame pleural ni neumotórax.
Impresión: Pequeño nódulo pulmonar de naturaleza indeterminada.